Tomografía computada de tórax

Descripción de hallazgos:
Traquea y bronquios principales permeables. Parénquimas pulmonares de volumen y arquitectura normal. Bandas atelectásicas en ambas lóbulos inferiores. No observo nódulos pulmonares sospechosos. En el mediastino no se demostró adenopatías. Corazón y grandes vasos mediastínicos de calibre, y trayecto normales. No hay derrames pleural, ni pericárdico. No se demostró lesiones óseas sospechosas.

Impresión:
Sin evidencia de diseminación torácica.